TC de tórax

Hallazgos:
Árbol traqueo-bronquial principal permeable. Leve engrosamiento bronquial escasas imágenes de impactación mucosa en lóbulo inferior derecho, el cual se observa mejor insuflados que en estudio previo. Pulmones sin imágenes de condensación ni nódulos sospechosos. Bandas parenquimatosas densas en lóbulo medio y língula. Lesión quística de 16 mm en el segmento superior del lóbulo inferior izquierdo, que con respecto a estudio previo de sus paredes se han hecho mas delgadas. Superficies pleurales sin alteraciones. Derrame pericárdico leve, de menor cuantía que en estudio previo. Corazón de tamaño normal. Grandes vasos mediastínicos de trayecto y calibre normales. No se observan linfonodos mediastínicos aumentados de tamaño. Esqueleto torácico sin lesiones traumáticas ni infiltrativas evidentes.

Impresión:
Control de neumonía que muestra mayor grado de insuflación del lóbulo inferior derecho, disminución del derrame pericárdico, y adelgazamiento de las paredes de la lesión quística del lóbulo inferior izquierdo con respecto al estudio previo. No hay lesiones pulmonares nuevas.